TOMOGRAFÍA COMPUTADA DE TÓRAX

ANTECEDENTES CLÍNICOS:
Derrame pleural en estudio y adenopatías.

HALLAZGOS:
Tráquea y bronquios: Engrosamiento de paredes bronquiales, mayor en el pulmón derecho, particularmente en el lóbulo inferior. Parénquima: Opacidades nodulares con atenuación en vidrio esmerilado y condensación peribronquial en el lóbulo superior izquierdo. Similar hallazgo de menor cuantía en el lóbulo superior derecho. Condensación con disminución de volumen en los segmentos basales del lóbulo inferior derecho de distribución peribronquial. Atelectasia parcial del lóbulo medio. Pleura: Catéter de drenaje pleural basal derecho. Mínimo derrame pleural. Mínimo neumotórax derecho. Arteria pulmonar de calibre conservado. Aorta torácica de calibre normal. Aterosclerosis aórtica y coronaria. Corazón aumentado de tamaño. Ganglio: Adenopatías mediastínicas e hiliares bilaterales de hasta 18 mm. Adenopatías cervicales inferiores derechas de hasta 26 mm en el eje mayor. Adenopatía retrocrural de 11 mm. Estructura ósea: Sin lesiones. Pared torácica: Lesión lipomatosa intermuscular posterolateral derecha.

IMPRESIÓN:
Disminución del derrame pleural derecho. Mínimo neumotórax derecho. Focos de relleno alveolar peribronquiales, posiblemente inflamatorios. Adenopatías hiliares y mediastínicas sin cambios.